Tomografía computada de tórax
Hallazgos: Tráquea y bronquios principales permeables. En el parénquima pulmonar persiste de similar tamaño los nódulos pulmonares no calcificados descritos en examen previo, uno en lóbulo medio, uno en segmento superior del lóbulo inferior derecho y el de mayor tamaño en el segmento lingular superior a izquierda, no han variado significativa respecto a control previo. A nivel de mediastino se ha hecho evidente una adenopatía paratraqueal inferior, a nivel de la ventana aorto pulmonar de 9 mm. de diámetro menor no evidente en estudio previo y linfonodos aumentados de tamaño hasta 5 mm. en la región hiliar derecha. Aorta de la arteria pulmonar permeables, de calibre normal. Corazón de tamaño normal, no hay alteraciones pericárdicas. Reservorio de quimioterapia en pared torácica superior izquierda con su extremo distal a nivel de la vena cava superior. Resto del examen sin variaciones significativas.
Impresión: Control de nódulos pulmonares, estables. Aumento de tamaño de linfonodos mediastínico e hiliar derecho.